Descripción de hallazgos:
Árbol traqueo bronquial principal permeable. Discreto engrosamiento de la pared bronquial bilateral. No se observan imágenes de condensación, nódulos sospechosos, derrame pleural ni neumotórax. 2 pequeños nódulos calcificados menores a 3 mm ubicados en el segmento anterior del lóbulo superior derecho y lingular inferior a izquierda, benignos. Enfisema pulmonar de predominio paraseptal , mayor en los lóbulos superiores. Pleura y pericardio sin lesiones. Corazón de tamaño normal. Grandes vasos mediastínicos de calibre y trayecto normal. La aorta ascendente mide 29 mm y el tronco de la arteria pulmonar mide 22 mm. Ateromatosis del origen de los troncos supraaorticos, de arterias coronarias y aórtica, con fina placa calcificada en la pared anterior de la aorta ascendente proximal y algunas placas calcificadas en arco y aorta descendente. No se observan linfonodos mediastínicos aumentados de tamaño. Esqueleto torácico sin lesiones destructivas. Calcificación de 2 mm en el seno renal izquierdo, sin hidronefrosis. Pequeño nódulo hipodenso exofítico renal izquierdo de 7 mm, pudiera corresponder a quiste. Calcificaciones puntiformes en glándula suprarrenal izquierda y calcificaciones hepáticas.

Impresión diagnóstica:
Enfisema pulmonar. Ateromatosis cálcica aórtica, de troncos supraaórticos y de vasos coronarios. Nefrolitasis izquierda no obstructiva.